Tomografía computada de tórax
Descripción de hallazgos: Vía aérea principal permeable, con secreciones en la tráquea y los bronquios principales. No se observa focos de condensación ni nódulos pulmonares de morfología sospechosa. Leve enfisema pulmonar paraseptal y centroacinar. No se observa derrame pleural. Grandes vasos mediastínicos permeables y de calibre normal, con algunas calcificaciones parietales en el arco aórtico. Corazón de tamaño conservado. Calcificaciones coronarias. No se observa derrame pericárdico. Linfonodos mediastínicos de tamaño normal. No se observa lesiones óseas de carácter agresivo.
Impresión: Enfisema pulmonar. Ateromatosis aortocoronaria.